INFORME DE TC DE TÓRAX

DESCRIPCIÓN DE HALLAZGOS:
Artefacto de movimiento respiratorio. Vía aérea principal permeable, con tubo traqueal a 45 mm de la carina. Leve enfisema paraseptal, sin cambios. Bula apical derecha de 19 mm. Focos de condensación bilaterales de predominio en los lóbulos superiores, de discreta menor densidad. Las extensas opacidades de vidrio esmerilado bilaterales difusas han aumentado significativamente en extensión. Se asocian algunas áreas de engrosamiento liso de los septos. Se agregado consolidación - atelectasia casi completa del lóbulo inferior derecho y parcial del lóbulo inferior izquierdo. Leve derrame pleural derecho no loculado, de similar cuantía. Dilatación de la arteria pulmonar de 43 mm, de similar magnitud. Restantes grandes vasos mediastínicos de calibre normal. Corazón de tamaño normal. No se observa derrame pericárdico. Linfonodo axilar derecho de 10 mm. No se observan mediastínicos mayores de 10 mm. No se identifican lesiones óseas de aspecto agresivo. Catéter epicutáneo derecho con extremo distal insinuado en vena subclavia. Catéter epicutáneo izquierdo con un loop intravascular y extremo distal en vena innominada. Catéter yugular derecho con extremo distal en cava superior. Sonda gástrica avanzada al abdomen.

IMPRESIÓN:
Extensa neumonía multifocal con mayor extensión de las opacidades en vidrio esmerilado. Las características de estas últimas sugieren también descartar sobreinfección por agente oportunista. Consolidación posiblemente atelectásica de lóbulos inferiores. Leve derrame pleural derecho sin cambios.